Informe de TC de tórax
Hallazgos: Aorta torácica de calibre normal en todos sus segmentos, sin imágenes sugerentes de flaps de disección ni de rotura. El resto de los grandes vasos del mediastino presentan calibre normal. Marcapasos pectoral izquierdo con electrodos en aurícula y ventrículo derechos. Corazón de tamaño normal. Mínimo derrame pleural izquierdo. Foco de condensación basal posterior izquierdo. Linfonodos mediastínicos de tamaño normal. Pequeña hernia hiatal por deslizamiento.
Impresión diagnóstica: Examen sin evidencias de síndrome aórtico agudo. Foco de condensación basal posterior izquierdo con mínimo derrame pleural. Pequeña hernia hiatal por deslizamiento.